Descripción de hallazgos: Vía aérea central permeable. Foco de condensación del segmento basal lateral del lóbulo inferior derecho. Se identifica opacidades en vidrio esmerilado, parcheadas, en el lóbulo superior derecho, con engrosamiento de las paredes bronquiales. Otro foco de condensación más pequeño en el LII. Mínimo derrame pleural derecho, laminar. Corazón de tamaño normal. Grandes vasos mediastínicos de trayecto y calibre normales. Adenopatías paratraqueales inferiores y hiliares derechas de hasta 12 mm, posiblemente reactivas. Esqueleto torácico sin lesiones destructivas evidentes. Vía venosa central yugular derecha, con extremo distal insinuado en la aurícula derecha. En los cortes abdominales se visualizan masas heterogéneas peritoneales y mesentéricas conocidas y visualizadas en estudios previos, la ubicada en el cuadrante superior izquierdo impresiona haber aumentado de tamaño.
Impresión diagnóstica: Foco de condensación basal derecho y opacidades en vidrio esmerilado del lóbulo superior derecho que sugieren un compromiso inflamatorio infeccioso. Adenopatías mediastínicas, posiblemente reactivas. Masas abdominales parcialmente visibles, ya visualizadas en múltiples estudios previos, con aumento del tamaño de la ubicada en el cuadrante superior izquierdo.